Tomografía computada de tórax

Descripción de hallazgos:
Árbol traqueo-bronquial principal permeable. Pulmones sin foco de condensación. Pequeños nódulos pulmonares menores de 5 mm periféricos en el lóbulo inferior derecho, sin cambios. No han aparecido nuevos nódulos. No se observa derrame pleural. Corazón de tamaño normal. Pericardio sin alteraciones. Grandes vasos mediastínicos de trayecto y calibre normales. No se observa linfonodos mediastínicos aumentados de tamaño. Esqueleto torácico sin evidencia lesiones traumáticas ni destructivas. Se mantiene el aumento de tamaño de la glándula tiroides. Reservorio de quimioterapia en región pectoral anterior derecha con catéter con extremo distal en la unión cavo atrial.

Impresión diagnóstica:
Nodulillos pulmonares en el lóbulo inferior derecho, sin cambios. Bocio difuso.